Tomografía computada de tórax
Hallazgos: Arbol tráqueo bronquial principal permeable. No se observan linfonodos mediastínicos aumentados de tamaño. Estructuras vasculares mediastínicas sin alteraciones, salvo una discreta elongación del tronco arterial braquio cefálico derecho. Tronco de la arteria pulmonar de calibre normal. Cámaras cardíacas de tamaño normal. Insuflación pulmonar adecuada. No se observa nódulos pulmonares. Densidades subpleurales hipoventilatorias en ambos lóbulos inferiores las que desaparecen en decúbito prono. Aumento de tamaño de la glandula tiroidea, con numerosos nodulos y algunas calcificaciones en el lobulo derecho.
Impresión diagnóstica: Examen sin evidencias de diseminación intratorácica de su enfermedad de base. Bocio multinodular.